Informe de TC de tórax
Hallazgos: Examen técnicamente adecuado, con buena opacificación de la arteria pulmonar y sus ramas. No se observan defectos de llene en el árbol arterial pulmonar, la aorta torácica ni troncos arteriales supraaórticos, compatibles con trombos. Vasos venosos no evaluables en este estudio sin fases tardías. Tronco de la arteria pulmonar de 21 mm de diámetro. Cámaras cardiacas de tamaño conservado, con relación VD/VI < 1. Grandes vasos mediastínicos sin alteraciones. Linfonodos hiliares y mediastínicos de tamaño normal. Superficies pleurales y pericardio sin alteraciones. Árbol traqueo-bronquial principal permeable. Enfisema centrolobulillar y paraseptal sustancial de predominio en lóbulos superiores, con bulas enfisematosas de hasta 40 mm. Fracturas antiguas consolidadas bilaterales. Lesiones hipodensas renales bilaterales, que pudiesen corresponder a quistes.
Impresión diagnóstica: Examen sin evidencias de trombosis arterial o venosa. Enfisema pulmonar asociado bulas enfisematosas.